Informe de TC de tórax
Hallazgos: Insuflación pulmonar adecuada. Pequeños nódulos calcificados de aspecto benigno en el segmento basal posterior del lóbulo inferior derecho y segmento superior del lóbulo inferior izquierdo, sin cambios. Pequeños nódulos no mayores de 2 mm de diámetro en el segmento apico-posterior del lóbulo superior izquierdo, también sin variaciones. El nódulo del segmento basal lateral del lóbulo inferior derecho de 2 mm ha desaparecido. No han aparecido otras imágenes nodulares. No se observa foco de condensación. El árbol traqueobronquial principal se observa permeable. Cámaras cardíacas de tamaño normal. No se observa linfonodos mediastínicos aumentados de tamaño.
Impresión diagnóstica: Nódulos pulmonares calcificados de aspecto benigno. Pequeños nódulos pulmonares de naturaleza indeterminada.